TC de tórax
Hallazgos: Aorta elongada con aneurisma fusiforme de la aorta en sus segmentos ascendente y descendente, que presenta un diámetro máximo a nivel de la aorta ascendente. Placas de ateroma parcialmente calcificadas a nivel del arco aórtico y aorta descendente. Placas son irregulares, y algunas de ellas ulceradas en el cayado aórtico inmediatamente distal nacimiento de la arteria subclavia izquierda Medidas de la aorta: Segmento Medida (mm) Anillo valvular aórtico 39 x 30 Porción sinusal 45 x 42 x 40 Unión sino-tubular 44 x 42 Aorta ascendente proximal 49 x 47 Aorta ascendente distal 45 x 42 Arco aórtico transverso 44 x 41 Arco aórtico distal 39 x 30 Istmo 36 x 29 Aorta descendente 45 x 36 Tronco de la arteria pulmonar de 29 mm de diámetro. Corazón de tamaño aumentado. Ateromatosis cálcica de arterias coronarias. Linfonodos mediastínicos de tamaño normal. Superficies pleurales y pericardio sin alteraciones. Árbol traqueo-bronquial principal permeable. No se observa imágenes de condensación ni nódulos sospechosos. Atelectasias subsegmentarias en el lóbulo inferior derecho. Esqueleto torácico sin lesiones traumáticas ni destructivas.
Impresión: Aneurisma de la aorta torácica, sin signos de complicación. Cardiomegalia. Ateromatosis aórto- coronaria. Placas de ateroma complejas en el cayado aórtico.